Informe de TC de tórax
Hallazgos: Tráquea y bronquios permeables, de calibre conservado. Parénquima pulmonar de estructura normal, sin focos de condensación ni nódulos sospechosos. Superficies pleurales normales, sin derrame. Grandes vasos del mediastino de trayecto y calibre conservado. Placas de ateroma en la pared aórtica. Corazón de tamaño normal. Adenopatías mediastínicas, la de mayor tamaño subcarinal de 16 mm. de diámetro menor. Linfonodo cervical inferior derecho levemente aumentado de tamaño. No se observa una glándula tiroidea. Nódulo de mama derecha de 13 mm. Lesiones óseas líticas en columna cervical, dorsal y lumbar compatible con compromiso secundario.
Impresión diagnóstica: Metástasis óseas. Adenopatías mediastínicas. Nódulo de mama derecha.